TC de tórax
Hallazgos: Vía aérea central permeable. Pulmones adecuadamente insuflados. No se observa condensación ni nódulos sospechosos. Atelectasia subsegmentaria basal izquierda. No se identifica derrame pleural ni neumotórax. Corazón de tamaño normal. Pericardio sin alteraciones. No se observa linfonodos mediastínicos aumentados de tamaño. Discreta cantidad de tejido tímico remanente en mediastino anterior. No se identifican nódulos ni masas. Esqueleto óseo sin alteraciones. Tiroides aumentada de tamaño, con nódulos bilaterales. Lesión hepática hipodensa en el segmento VIII que mide 11 mm.
Impresión diagnóstica: Bocio nodular. Lesión focal hepática de naturaleza indeterminada.